Tomografía computada de tórax
Hallazgos: Examen técnicamente adecuado, con buena opacificación de las arterias pulmonares y sus ramas. No se observan defectos de llene en el árbol de arteria pulmonar sugerentes de trombos. Tronco de la arteria pulmonar de calibre conservado, presenta un diámetro de 24 mm. Resto de grandes vasos mediastínicos de trayecto y calibre normales. Cámaras cardíacas de tamaño conservado, con relación ventrículo derecho/ventrículo izquierdo < a 1. No se identifican linfonodos mediastínicos aumentados de tamaño. No se observa derrame pleural. No se observa derrame pericárdico. Árbol traqueo-bronquial permeable. En el lumen de los bronquios principales se identifica escaso contenido mucoso. Engrosamiento de las paredes bronquiales. Pulmones sin nódulos pulmonares mayores de 3 mm ni focos de condensación.
Impresión diagnóstica: Examen sin evidencias de tromboembolismo pulmonar actual.